DESCRIPCIÓN DE HALLAZGOS:
Arbol tráqueo principal permeable. No se observan focos de condensación. Persiste sin cambios el pequeño nódulo del segmento lateral en el lóbulo medio. No han aparecido otros nódulos. Superficies pleurales y pericardio sin alteraciones. Corazón de tamaño conservado. Grandes vasos mediastínicos de trayecto conservado. Mínima dilatación de la región sinusal de la raíz aórtica, sin cambios significativos. Reservorio de quimioterapia en hemitórax izquierdo con catéter venoso transcurriendo por vena yugular interna izquierda la que impresiona obliterada. La vena subclavia izquierda es de pequeño calibre. Linfonodos mediastínicos de tamaño conservado. Esqueleto torácico sin lesiones traumáticas ni sustitutivas.

IMPRESIÓN:
Pequeño nódulo pulmonar derecho sin cambios. Signos de trombosis crónica de vena yugular interna derecha.